Descripción de hallazgos: Examen técnicamente adecuado, con buena opacificación de la arteria pulmonar y sus ramas. No se observan defectos de llenado en el árbol arterial pulmonar compatibles con trombos. En particular, no se identifican vasos pulmonares anómalos o shunts pulmonares. Tronco de la arteria pulmonar de calibre normal, mide 27 mm de diámetro. Cámaras cardiacas de tamaño conservado, con relación VD/VI < 1. Ateromatosis aórtica calcificada y no calcificada. Pequeñas adenopatías diafragmáticas anteriores de hasta 7 mm, sin cambios. Pericardio sin alteraciones. Derrame pleural leve a derecha y laminar a izquierda. Árbol traqueo-bronquial principal permeable. Opacidad nodular sólida periférica alargada en la língula de 22 mm, que contacta la cisura mayor y que no estaba presente en exámenes previos de abdomen. Esqueleto torácico sin lesiones traumáticas ni destructivas. Pequeñas calcificaciones en el lóbulo tiroideo izquierdo.
Impresión: Examen sin evidencias de tromboembolismo pulmonar. Opacidad pulmonar focal lingular, de naturaleza indeterminada, pudiera ser de origen inflamatorio. Derrame pleural derecho leve y laminar izquierdo. Pequeñas adenopatías diafragmáticas anteriores, sin cambios. Ateromatosis aórtica.